TC de tórax
Descripción de hallazgos: Vía aérea principal permeable. No se observa focos de condensación ni nódulos pulmonares de carácter sospechoso. Atelectasia de los segmentos basales posterior y lateral del lóbulo inferior izquierdo y subsegmentarias del lóbulo inferior derecho. Leve derrame pleural izquierdo, sin signos de complicación. Grandes vasos mediastínicos permeables y de calibre conservado. Catéter yugular derecho con extremo distal en vena cava superior. Corazón de tamaño normal, sin derrame pericárdico. No se observa adenopatías. Esqueleto torácico sin lesiones traumáticas o destructivas.
Impresión: Leve derrame pleural izquierdo. Atelectasia parcial del lóbulo inferior izquierdo.